TC DE TÓRAX
DESCRIPCIÓN DE HALLAZGOS: Árbol traqueo-bronquial principal permeable. Extensas opacidades en vidrio esmerilado, periféricas y peribroncovasculares, que compromete todo los lóbulos pulmonares, con engrosamiento septal con apariencia de empedrado, acompañada de algunos focos de condensación y bandas parenquimatosas principalmente en lóbulos inferiores. No se observa derrame pleural. Corazón aumentado de tamaño a expensa de las cámaras cardíacas izquierdas. Superficie pericárdica sin alteraciones. Grandes vasos mediastínicos de calibre normal. El tronco de la arteria pulmonar mide 29 mm. Linfonodo paratraqueal inferior derecho algo aumentado de tamaño, mide hasta 11 mm. Cambios degenerativos dorsales. En el esqueleto torácico no se observan lesiones óseas destructivas.
IMPRESIÓN DIAGNÓSTICA: Neumopatía multifocal con hallazgos altamente sospechosa de neumonia por COVID 19. Cardiomegalia. Linfonodo paratraqueal inferior derecho aumentado de tamaño.